Hallazgos:
Vía aérea principal permeable. No se identifica focos de condensación ni nódulos de carácter sospechoso. Atelectasias bibasales. Leve derrame pleural bilateral, algo mayor a izquierda. No se observa derrame pericárdico. No se observa adenopatías mediastínicas. Grandes vasos mediastínicos de trayecto calibre normal. Ateromatosis cálcica de la aorta, vasos supraaórticos y coronarias. Corazón de tamaño normal con algunas calcificaciones de la válvula aórtica. No se identifica lesiones óseas traumáticas o destructivas. Neumoperitoneo y neumorraquis, en contexto postquirúrgico. Sonda de alimentación con extremo distal en estómago. Catéter yugular derecho con extremo distal en vena cava superior. Mínimo enfisema de partes blandas en la región dorsolumbar. Leve moderada cantidad líquido libre peritoneal, principalmente periesplénico y en gotera parietocólica izquierda.

Impresión:
Leve derrame pleural bilateral. Ateromatosis aortocoronaria.